Tomografía computada de tórax

Descripción de hallazgos:
Arbol tráqueo bronquial principal permeable. Persisten los pequeños focos de bronquiolitis en los lóbulos superiores y en la periferia del lóbulo medio sin cambios respecto a estudio previo. No se observan imágenes de condensación ni derrame pleural. Nódulo triangular del lóbulo medio con aspecto de linfonodo sin cambios. No se observan linfonodos mediastínicos mayores a 10 mm. Corazón de tamaño conservado. Grandes vasos mediastínicos de trayecto y calibre normal.

Impresión:
Control de foco de bronquiolitis bilateral sin cambios respecto a estudio previo.